Informe de TC de tórax
Descripción de hallazgos: Aorta torácica de calibre y trayecto conservados en todos sus segmentos, con ateromatosis parcialmente calcificada de su pared con superficie irregular a nivel del arco aórtico y aorta descendente, sin signos de complicación. Medidas de la aorta: Segmento Medida (mm) Anillo valvular aórtico 29 Porción sinusal 32 Unión sino-tubular 29 Aorta ascendente proximal 31 Aorta ascendente distal 31 Arco aórtico transverso 30 Arco aórtico distal 30 Istmo 30 Aorta descendente 28 Tronco de la arteria pulmonar de 24 mm de diámetro. Ateromatosis cálcica coronaria y de ramas supraaórticas. Corazón de tamaño normal. Linfonodos mediastínicos de tamaño normal. Superficies pleurales y pericardio sin alteraciones. Árbol traqueo-bronquial principal permeable. Pulmones adecuadamente insuflados, sin imágenes de condensación. Algunos nódulos pulmonares sólidos de hasta 3 mm. Leve enfisema pulmonar. Opacidades lineales tenues en la periferia del lóbulo medio asociado a algunas bronquilectasias por tracción, de aspecto residual. Esqueleto torácico sin lesiones. Nódulos tiroideos derechos hipodensos de hasta 10 mm.
Impresión diagnóstica: Enfermedad ateromatosa aorto-coronaria y de vasos supraaórticos. Leve enfisema pulmonar. Nódulos tiroideos derechos.